TC de tórax

Hallazgos:
Árbol traqueo bronquial principal permeable. No se observan focos de condensación ni nódulos mayores de 4 mm. Mínimo enfisema paraseptal en lóbulos superiores. Fina banda parenquimatosa de aspecto atelectásico en el lóbulo superior derecho. No se observa derrame pleural ni neumotórax. Grandes vasos mediastínicos de trayecto y calibre normales. Corazón de tamaño normal. No se observa derrame pericárdico. No se observan linfonodos mediastínicos aumentados de tamaño. Esqueleto torácico sin alteraciones.

Impresión diagnóstica:
Mínimo enfisema pulmonar. Fina banda atelectásica en lóbulo superior derecho.